Hallazgos:
Enfisema pulmonar de predominio paraseptal en los lóbulos superiores, sin cambios. Persiste un tenue patrón en vidrio esmerilado de distribución centrolobulillar en las regiones medias y superiores de ambos pulmones. Los nódulos de 4 mm en el lóbulo superior y segmento superior del lóbulo inferior a derecha no presentan variaciones de tamaño ni morfología. No han aparecido otros nódulos. No se observan focos de condensación ni derrame pleural. Corazón y grandes vasos sin cambios. Arterio-esclerosis aórtica y de arterias coronarias. Linfonodos hiliares y mediastínicos de tamaño normal. Pequeña hernia hiatal por deslizamiento.

Impresión:
Enfisema pulmonar. Nódulos pulmonares estables al comparar con estudio previo. Arterioesclerosis aórtica y coronaria.